Hallazgos: Árbol traqueo-bronquial principal permeable. No se observan imágenes de condensación. Superficies pleurales y pericardio sin alteraciones. Corazón de tamaño normal. Grandes vasos mediastínicos de trayecto y calibre normales. No se observan linfonodos mediastínicos aumentados de tamaño. Cambios degenerativos de columna dorsal. Esqueleto torácico sin lesiones traumáticas ni sustitutivas.
Impresión: Sin evidencias de diseminación intratorácica de su enfermedad de base